Hallazgos: Vía aérea principal permeable. No se observa imágenes de condensación. No se observan nódulos pulmonares sospechosos. No se observa derrame pleural. Focos de leve engrosamiento pleural nodular con calcificaciones puntiformes en lóbulo superior derecho y lóbulo inferior izquierdo. Grandes vasos mediastínicos permeables y de calibre conservado, con placas de ateroma parcialmente calcificadas en aorta y tronco supraaórticos. Elongación de los troncos supraaórticos. Corazón de tamaño conservado. Calcificaciones en arterias coronarias. Linfonodos paraesofágicos y en ligamentos pulmonares de hasta 8 mm. Linfonodos paratraqueales derechos calcificados. Esófago distendido, con contenido líquido aéreo. Pequeña hernia hiatal por deslizamiento. Nódulos tiroídeos bilaterales, algunos de ellos parcialmente calcificados, en mayor de ellos a izquierda de 23 mm.
Impresión diagnóstica: Pequeñas calcificaciones pleurales inespecíficas. Adenopatías paraesofágicas y de ligamentos pulmonares. Ateromatosis cálcica de aorta, arterias coronarias y troncos supraaórticos. Pequeña hernia hiatal por deslizamiento.